Tomografía computada de tórax

Hallazgos:
No se observan defectos de llene en el árbol arterial pulmonar compatibles con trombos. Tronco de la arteria pulmonar de 19 mm de diámetro. Dilatación auricular derecha, con relación VD/VI < 1. En el ventrículo derecho se observa masa hipodensa de aproximadamente 32mm de diámetro sin claro plano de clivaje con las paredes ventriculares. Dilatación de la vena cava inferior. No se observan linfonodos mediastínicos aumentados de tamaño. Leve derrame pleural bilateral con un tubo de drenaje con su extremo en la base derecha. Leve neumotórax bilateral. Moderado derrame pericárdico. Colección densa mediastínica anterior de con un tubo de drenaje en su interior, de aproximadamente 19 x 75 x 90mm Árbol traqueo-bronquial principal permeable. Condensación-atelectasia de los segmentos basal posterior y lateral del lóbulo inferior izquierdo. Atelectasias subsegmentarias basales derechas. Alambres de esternotomía continuos. Elementos de sutura metálica en la pared torácica anterior. Líquido peritoneal peri hepático y periesplénico.

Impresión:
Examen sin evidencias de tromboembolismo pulmonar. Colección con densidad hemática mediastínica anterior. Leve derrame pleural bilateral. Leve neumotórax bilateral. Condensación-atelectasia de los segmentos basal posterior y lateral del lóbulo inferior izquierdo de posible origen inflamatorio-infeccioso. Atelectasias subsegmentarias basales derechas. Masa intraventricular derecha residual post tumorectomía parcial. Dilatación auricular derecha. Moderado derrame pericárdico. Dilatación de vena cava inferior. Ascitis.